Informe de TC de tórax

Hallazgos:
Artefacto de movimiento que limita el estudio. Árbol traqueo-bronquial principal permeable. Engrosamiento parietal bronquial e imágenes sugerentes de impactaciones mucosas en lóbulos inferiores. Atelectasia parcial del LM y subsegmentarias de lóbulos inferiores. No se observa imágenes de condensación ni nódulos. Derrame pleural laminar bilateral. Corazón de tamaño normal. Pericardio fino. Grandes vasos mediastínicos permeables y de calibre normales. Elongación de la aorta y troncos supraaórticos. Placas parcialmente calcificadas en la pared de la aorta. Adenopatía hiliar izquierda de 10 mm. Esqueleto torácico sin lesiones de aspecto agresivo. Cambios degenerativos multisegmetarios de la columna dorsal.

Impresión diagnóstica:
Sin evidencia de neumonía. Signos inflamatorios de la vía aérea en lóbulos inferiores ¿microaspiración?. Adenopatía hiliar izquierda, posiblemente reactiva. Derrame pleural laminar bilateral. Atelectasia parcial del lóbulo medio y subsegmentarias de lóbulos inferiores. Ateromatosis aórtica.